Tomografía computada de tórax
Antecedentes clínicos: Leucemia de reciente diagnóstico. Neumonía multifocal. No se cuenta con estudios previos para comparar.
Descripción de hallazgos: Tráquea y bronquios permeables. Dilataciones bronquiales cilíndricas en la base izquierda. Focos de condensación en los lóbulos superiores y en el lóbulo inferior izquierdo con disminución de volumen y broncograma aéreo. En algunos cortes en las condensaciones presentan un respeto periné lobulillar. En las bases pulmonares se observa leve aumento de atenuación en vidrio esmerilado y pequeñas imágenes de relleno alveolar en la base izquierda. Aorta torácica y arteria pulmonar de calibre conservado. Corazón de tamaño normal. Linfonodos mediastínicos levemente aumentados de tamaño, menores de 10 mm Estructura ósea sin lesiones destructivas o infiltrativas.
Impresión: Focos de condensación pulmonar bilaterales que pueden estar en contexto de la evolución de su neumonía o corresponder a focos de neumonía organizada. Ganglios mediastínicos levemente aumentados de tamaño.